Tomografía computada de tórax
Hallazgos: Adquisición en supino, con artefacto de movimiento que limita parcialmente el estudio. Tubo traqueal a nivel de la carina, insinuado a bronquio fuente derecho. Respecto a control previo no se observa cambios significativos en la extensión del compromiso parenquimatoso global, pero ha aumentado la densidad de los focos de condensación de los segmentos más posteriores de lóbulos inferiores y superiores, y, por el contrario, ha disminuido en segmento anterior del LSD y LM. Persiste la disminución del volumen pulmonar y distorsión de la arquitectura bronquial. No se ha agregado derrame pleural ni pericárdico. Corazón de tamaño normal. Calcificaciones coronarias y en aorta descendente. Grandes vasos mediastínicos de trayecto y calibre normales. Se ha instalado un catéter venoso central yugular izquierdo con extremo distal en atrio derecho. Catéter venoso de inserción periférica izquierdo con extremo distal en vena innominada sin cambios. Linfonodos mediastínicos menores de 10 mm. Sonda enteral con extremo distal acodado en fondo gástrico. Contenido espontáneamente denso en vesícula biliar formando un nivel. Pequeña calcificaciones tiroideas izquierdas y microlitiasis renal no obstructiva, sin cambios. No se observa lesiones óseas de aspecto agresivo.
Impresión diagnóstica: Similar extensión del compromiso parenquimatoso pulmonar, con aumento de densidad de las condensaciones en segmentos posteriores de lóbulos superiores e inferiores y disminución en segmentos antideclives, que impresiona secundario a cambio de posición de prono a supino. Tubo traqueal bajo, insinuado a bronquio fuente derecho. Contenido denso en vesícula biliar, posiblemente barro biliar y/o microlitiasis. Resto sin cambios.